Informe de TC de tórax

Descripción de hallazgos:
Examen técnicamente adecuado, con buena opacificación de la arteria pulmonar y sus ramas. No se observa defectos de llene en el árbol arterial pulmonar compatibles con trombos. Tronco de la arteria pulmonar de 26 mm de diámetro. Cámaras cardiacas de tamaño conservado, con relación VD/VI < 1. Stent coronario izquierdo Placa hipodensa parietal, de contornos irregulares en arco aórtico. Resto de vasos mediastínicos sin alteraciones. . No se observa adenopatías mediastínicas. Árbol traqueo-bronquial principal permeable. Enfisema pulmonar moderado paraseptal y centrolobulillar. Opacidades nodulares en vidrio esmerilado bilaterales, de predominio basal y algunos pequeños focos de condensación peribroncovascular en el LII. No se observa nódulos sospechosos. Esqueleto torácico sin lesiones infiltrativas ni destructivas evidentes.

Impresión:
Examen sin evidencias de tromboembolismo pulmonar. Opacidades en vidrio esmerilado y pequeños focos de condensación bilaterales, probablemente en contexto inflamatorio-infeccioso. Enfisema pulmonar moderado. Ateromatosis aórtica.